TC de tórax

Descripción de hallazgos:
Árbol traqueo-bronquial principal permeable. Tubo traqueal insinuado en origen del bronquio principal derecho. Pulmones hipoinsuflados. Áreas de vidrio esmerilado en los segmentos basales posterior y lateral de ambos lóbulos inferiores, asociados a focos de condensación, más acentuados a izquierda. Superficies pleurales y pericardio sin alteraciones. Catéter de drenaje pig tail bilateral ingresando por aspecto póstero lateral de la pared torácica con su extremo distal en la región posterior y basal Corazón de tamaño normal. Grandes vasos mediastínicos de trayecto y calibre normales. El tronco de la arteria pulmonar mide 25 mm. Catéter venoso yugular derecho con extremo distal en la aurícula drecha. Ateromatosis cálcica de arterias coronarias. No se observan linfonodos mediastínicos aumentados de tamaño. Sonda enteral avanzada hasta asas de intestino delgado. Esqueleto torácico sin lesiones traumáticas ni infiltrativas evidentes.

Impresión:
Focos de condensación y áreas de vidrio esmerilado en segmentos posteriores y laterales de ambos lóbulos inferiores de origen inflamatorio-infeccioso. Ateromatosis cálcica de arterias coronarias. Tubo traqueal en posición baja.